Informe de TC de tórax

Hallazgos:
Tráquea y bronquios permeables y de calibre normal. En el parénquima pulmonar no se observan focos de condensación. Pequeños granulomas calcificados en el pulmón derecho. Superficies pleurales normales. Grandes vasos de configuración y calibre conservado. Corazón de tamaño normal. No se observan linfonodos hiliares o mediastínicos aumentados de tamaño. No se observan adenopatías en las regiones cervicales inferiores ni axilares.

Impresión diagnóstica:
Examen sin hallazgos significativos.